TC de tórax

Hallazgos:
Enfisema pulmonar centro lobulillar y paraseptal mayor en las regiones superiores. Pequeños granulomas calcificados bilaterales. Nódulo periférico en el lóbulo superior izquierdo de aspecto benigno. Superficies pleurales normales. Grandes vasos de configuración normal. La aorta ascendente mide 3,1 cm. y la aorta descendente 2,4 . El tronco de la arteria pulmonar principal mide 3,2 cm. Ateromatosis de arterias coronarias. Corazón de tamaño normal. Linfonodos mediastínicos calcificados. Hígado de superficie nodular Esplenomegalia.

Impresión:
Enfisema pulmonar centro lobulillar y paraseptal. Nódulo periférico en el lóbulo superior izquierdo de aspecto benigno. Ateromatosis de arterias coronarias. Aumento de calibre de la arteria pulmonar. Signos de daño hepático crónico e hipertensión portal.